TC de tórax

Descripción de hallazgos:
Árbol tráqueo bronquial principal permeable. Los nódulos pulmonares han aumentado de tamaño, la evolución cronológica se muestra en la siguiente tabla: NÓDULO 30 de noviembre 2011 23 de febrero 2012 ACTUAL Segmento lateral LM 9,6 mm 6,7 mm 9 mm Segmento basal lateral LID 13 mm 9 mm 11,3 mm Segmento superior LID 6 mm 5,7 mm 6,6 mm Segmento basal posterior LII 9 mm 7,6 mm 9,9 mm Además se han agregado nuevos nódulos en el segmento basal anteromedial del LII y segmento superior del LID que miden 4 y 7 mm respectivamente. Las adenopatías mediastínicas igualmente han aumentado de tamaño. Una adenopatía paratraqueal anterior derecha que medía 11 mm. en el examen actual mide 17 mm., y una adenopatía aorto-pulmonar que medía 16 mm actualmente mide 21 mm. Persisten las múltiples lesiones óseas líticas costales, clavícula derecha, con menor componente de partes blandas. No se advierte nuevas lesiones. Persiste enfisema pulmonar de carácter leve y predominio en lóbulos superiores.

Impresión:
Control de neoplasia renal, con aumento de tamaño de las lesiones secundarias pulmonares y adenopatías mediastínicas. Implantes óseos secundarios. Enfisema pulmonar